Descripción de hallazgos: Árbol traqueo bronquial principal permeable. Pulmones adecuadamente insuflados, sin imágenes de condensación. Nódulo ovalado de hasta 9 mm en el segmento apical del lóbulo superior derecho (imagen 77). Nódulo de 4 mm en el segmento posterior del lóbulo superior derecho (imagen 109). Nódulo de 3 mm en el segmento superior del lóbulo inferior derecho,(imagen 162). Nódulo en vidrio esmerilado de 3 mm en el segmento basal lateral del lóbulo inferior derecho (imagen 194). Los nódulos descritos no han variado forma significativa y no se han agregado nuevos nódulos. Superficies pleurales y pericárdicas sin alteraciones. Corazón de tamaño normal. Ya no se observa el defecto de llene periférico en la aurícula izquierda. Grandes vasos mediastínicos de trayecto y calibre normales. Ateromatosis aórtica de carácter leve. No se observan linfonodos mediastinicos mayores de 10 mm de diámetro menor. Esqueleto torácico sin lesiones traumáticas ni destructivas evidentes. Tiroides aumentada de tamaño. Se realizó adquisición en espiración, que demostró atrapamiento aéreo significativo.
Impresión diagnóstica: Nódulos pulmonares, estables. Bocio. Resolución de trombo de aurícula izquierda. Ateromatosis aórtica. Alteración de la vía aérea de patrón obliterativo.